TC de tórax

Hallazgos:
Árbol tráqueo-bronquial principal permeable. Moderado derrame pleural derecho con atelectasia pasiva del segmento basal posterior del LID. Leve derrame pleural izquierdo. Enfisema centrolobulillar y pequeñas bulas con distribución predominante en lóbulos superiores. Grandes vasos mediastínicos de trayecto y calibre normal. No se observa linfonodos mediastínicos aumentados de tamaño. Corazón de tamaño aumentado principalmente en cavidades izquierdas. Válvulas protésicas aórtica y mitral. Aire en tronco venoso izquierdo y orejuela derecha. Ateromatosis del arco aortico y arterias coronarias, con algunas placas calcificadas. Pequeño nódulo tiroideo izquierdo hipodenso de 6.5mm. Alambres de cerclaje esternal continuos. Hígado de bordes nodulares, con crecimiento relativo del lóbulo caudado.

Impresión:
Derrame pleural moderado a derecha con atelectasia pasiva subyacente. Derrame pleural laminar izquierdo. Enfisema pulmonar leve. Cardiomegalia. Ateromatosis aortica y coronaria. Signos de daño hepático crónico. Pequeño nódulo tiroideo izquierdo.